Hallazgos: Reemplazo valvular aórtico con prótesis biológica. Reemplazo de la aorta ascendente con tubo protésico, el que muestra precedente de perfil hacía anterior en su porción más cefálica, de aproximadamente 10 mm de diámetro por 9 mm espesor, y que puede corresponder un pseudo aneurisma. se observa material hipodenso entre la prótesis y la aorta ascendente, que no ha variado en espesor, pero presenta erosión de la pared lateral izquierda, e incluso material insinuado hacia el tronco de arteria pulmonar. Disección residual extensa con sitio de entrada primario en el arco proximal, que se estenosa la bifurcación aórtica. Con dilatación moderada del segmento comprometido por disección que alcanza aproximadamente 40 mm, ubicada en la aorta descendente proximal que no ha variado significativamente. Varios sitios de re-entrada pequeños en segmento descendente torácico. El lumen falso se observa completamente permeable. La disección se extiende al origen de arteria braquiocefálica y la carótida izquierda, sin extenderse hacia distal con adecuada permeabilidad los troncos supraaórticos. Con respecto a estudio previo no hay cambios significativos. En el segmento abdominal se observa permeabilidad de tronco celíaco, arteria mesentérica superior y la renal derecha, nefrectomía izquierda. En el parénquima pulmonar se observa múltiples nódulos espiculados, que han aumentado, comparativamente tamaño movimiento un nódulo del lóbulo inferior izquierdo mide 19 versus 12 mm (imagen 129). No hay derrame pleural ni derrame pericárdico.
Impresión diagnóstica: Recambio de la aorta ascendente que muestra una imagen de pseudoaneurisma hacía anterior, material hipodenso periprotésico con signos de erosión de la pared de la pared lateral izquierda de la aorta hacia el tronco de arteria pulmonar con vaciamiento de leve cantidad de material trombótico hacia arteria pulmonar a este nivel. Disección residual extensa, con moderada dilatación, que no ha variado Múltiples nódulos pulmonares sugerentes de implantes secundarios, de mayor tamaño.